INFORME DE TC DE TÓRAX
HALLAZGOS: Árbol traqueo-bronquial principal permeable. Pulmones adecuadamente insuflados, con múltiples focos de condensación y vidrio esmerilado de distribución periférica y peribroncovascular, en todos los lóbulos, con mayor compromiso en la base pulmonar derecha. Se asocia a engrosamiento septal con apariencia "en empedrado" en algunas áreas. Superficies pleurales y pericardio sin alteraciones. Corazón de tamaño normal. Grandes vasos mediastínicos de trayecto y calibre normales. No se observan linfonodos mediastínicos aumentados de tamaño. Esqueleto torácico sin lesiones de carácter destructivo. Espondilosis dorsal alta.
IMPRESIÓN: Hallazgos compatibles con patrón típico de neumonía por COVID 19